Informe de TC de tórax
Hallazgos: Hidroneumotórax izquierdo, con colapso pulmonar importante. Drenaje pleural tipo pigtail en el seno costofrenico posterior izquierdo. Masa en el lobulo superior izquierdo, estenosando el bronquio lobar y amputando la division superior y lingular de éste. Lesion endobronquial en el segmento lingular. Septos engrosados en ambos lobulos superiores e inferiores, asociado a aumento de grosor del intersticio axial peribroncovascular y algunas areas de atenuación en vidrio esmerilado. Derrame pleural derecho de gran cuantía. Grandes vasos mediastínicos de trayecto y calibre normal. Nódulo de 6 mm en el segmento lateral del LID. Nódulo de 4 mm en el segmento superior del LII. No se observa linfonodos mediastínicos aumentados de tamaño. Corazón de tamaño normal. Derrame pericardico de moderada cuantía. Numerosas imágenes nodulares densas vertebrales, esternales, claviculares y costales.
Impresión: Hidroneumotórax izquierda. Drenaje pleural pigtail basal. Derrame pleural derecho. Imágenes compatibles con enfermedad metastásica (pulmonar y esquelética).